Hallazgos:
Examen limitado por movimientos respiratorios. Árbol traqueo bronquial principal permeable. Pulmones hipoinsuflados. No se observan focos de condensación. Nódulo calcificado de aspecto benigno, de 4 mm en el segmento ápico posterior del lóbulo superior izquierdo. Nódulos pulmonares bilaterales de 5 mm a izquierda en el segmento basal posterior y de 3 mm a derecha en el segmento basal lateral (este ultimo sin cambios desde TC previa del 2008). Opacidad periférica basal derecha de aspecto atelectásico. Tronco de arteria pulmonar mide 33 mm. Cámaras cardíacas levemente aumentada de tamaño, principalmente ventrículo izquierdo. No se observa derrame pleural ni pericárdico. No se observan linfonodos mediastínicos aumentados de tamaño. Esqueleto óseo sin alteraciones relevantes.

Impresión diagnóstica:
Nódulo pulmonar de aspecto indeterminado en LII. Signos de hipertensión pulmonar.